Tomografía computada de tórax
Hallazgos: Se compara con tomografía de 2017. Hallazgos. Vía aérea principal permeable. No se observan focos de condensación ni nódulos de carácter sospechoso. Pequeño linfonodo intrapulmonar cisural derecho, sin cambios. Bandas atelectásicas en la língula. Grandes vasos mediastínicos permeables y de calibre normal. Corazón de tamaño normal. No se observan adenopatías ni derrame pleural. Sin lesiones óseas de aspecto agresivo. Pequeña hernia diafragmática posterior derecha con contenido adiposo.
Impresión diagnóstica: Sin hallazgos patológicos.